Informe de TC de tórax

Hallazgos:
Árbol traqueo-bronquial principal permeable. Traqueocele posterolateral derecho. Ha disminuido en extensión el foco de condensación en el lóbulo inferior izquierdo. Disminución significativa de las opacidades en vidrio esmerilado bilaterales de distribución peribroncovasculares y periféricas. No han aparecido nuevos focos de condensación. Enfisema centrolobulillar y paraseptal leve. Leve derrame pleural bilateral, mayor a izquierda, no visible en estudio previo. No se observa nódulos sospechosos. Pericardio fino, sin alteraciones. Corazón de tamaño normal. Grandes vasos mediastínicos de trayecto y calibre conservados. Linfonodos mediastínicos paratraqueales superiores derechos y subaórticos de hasta 7 mm. Algunos linfonodos paratraqueales superiores y subcarinales calcificados. Linfonodo hiliar derecho de 9 mm. No se identifica lesiones óseas traumáticas ni infiltrativas.

Impresión diagnóstica:
Disminución de neumonía multifocal con foco predominante en el lóbulo inferior izquierdo. Leve derrame pleural bilateral, mayor a izquierda, no visible en estudio previo. Leve enfisema pulmonar. Resto del examen sin cambios significativos.